Tomografía computada de tórax

Hallazgos:
El árbol tráqueo bronquial principal se observa permeable. Bandas atelectásicas en ambos parénquimas pulmonares. Ateromatosis cálcica aórtica y coronaria. Corazón de tamaño aumentado a expensas de dilatación sacular dependiente del ventrículo izquierdo anivel de la punta de 70 x 47 mm, con múltiples calcificaciones periféricas, compatible con aneurisma. No observo derrame pericárdico. Mínimo derrame pleural a derecha. Algunos linfonodos mediastínicos aumentados de tamaño, midiendo hasta 12 mm de diámetro. Dilatación del tronco de la arteria pulmonar, midiendo 31 mm de diámetro.

Impresión diagnóstica:
Aneurisma calcificado de la punta del ventrículo izquierdo. Mínimo derrame pleural a derecha. Ateromatosis cálcica aórtica y coronaria. Adenoaptías mediastínicas, inespecíficas. Signos de hipertensión pulmonar.